Informe de TC de tórax
Descripción de hallazgos: Suficiente opacificación de la arteria pulmonar y sus ramas principales. No se observa defectos de llene en el árbol arterial pulmonar compatibles con trombos. Tronco de la arteria pulmonar de calibre normal, mide 24 mm de diámetro. Cámaras cardiacas de tamaño conservado, con relación VD/VI < 1. Árbol traqueo-bronquial principal permeable, con escasas secreciones traqueales. Han aparecido atelectasias en segmentos basales posteriores y laterales de los lóbulos inferiores, mayores a izquierda. Derrame pleural leve a izquierda y laminar a derecha. Ha aumentado de tamaño la adenopatía paracardíaca derecha de 8 a 11 mm. Restantes linfonodos hiliares, lesiones paravertebrales y óseas sin cambios respecto a estudio previo.
Impresión: Examen sin evidencias de tromboembolismo pulmonar. Derrame pleural leve a izquierda y laminar a derecha. Atelectasias bibasales, de predominio izquierdo, no visualizadas en TC previo. Resto del estudio sin cambios.